TOMOGRAFÍA COMPUTADA DE TÓRAX
HALLAZGOS: Tráquea y principal derecho permeables. Obstrucción parcial del bronquio principal izquierdo y completa del bronquio para el lóbulo inferior ipsilateral por contenido hipodenso. También hay ocupación luminal de los bronquios basales posteriores del lóbulo inferior derecho, no visible en estudio previo. Han disminuido las opacidades nodulares centrolobulillares bilaterales con morfología en árbol en brote de predominio basal. Resolución de los focos en vidrio esmerilado del segmento posterior de lóbulo superior derecho, segmento superior del lóbulo inferior derecho y del lóbulo superior izquierdo. Disminución de tamaño del foco de condensación situado con nivel hidroaéreo del segmento basal posterior del lóbulo inferior izquierdo, actualmente mide 28 mm. También han disminuido de tamaño los de foco de condensación con nivel hidroaéreo, en el segmento basal posterior del lóbulo inferior izquierdo, actualmente mide 37 mm de diámetro mayor en la lesión cavitada del mismo segmento, que no presenta nivel hidroaéreo. No han aparecido nuevas lesiones cavitadas. Persiste sin cambios el engrosamiento pleuroparenquimatoso apical bilateral y bandas parenquimatosas retractiles, posiblemente cicatriciales. Bulas bilaterales de similar tamaño. Corazón de tamaño normal. Superficies pleurales y pericardio sin alteraciones. Grandes vasos mediastínicos permeables de calibre conservado. Ateromatosis calcificada en arteria subclavias y arco aórtico. Persisten las adenopatías hiliares bilaterales, mayores a derecha, de hasta 12 mm. Esqueleto torácico sin lesiones agresivas evidentes.
IMPRESIÓN DIAGNÓSTICA: Disminución de los focos de condensación y nódulos centrolobulillares respecto al estudio previo. Hallazgos atípicos para neumonía por Covid-19. Lesiones cavitadas de menor tamaño. Aumento de la onstrucción bronquial bilateral por contenido hipodenso. Resto del estudio sin cambios significativos